Tomografía computada de tórax

Hallazgos:
Examen limitado por artefacto de movimiento respiratorio. Tráquea y bronquios principales permeables, engrosamiento difuso de las paredes bronquiales. Pulmones de volumen normal, área de menor densidad vascular y densidad radiológica en segmentos basales de los lóbulos inferiores. No observo enfisema significativo, tampoco áreas de consolidación. La aorta torácica de calibre normal presenta calcificación parietal moderada. Calcificación severa de los tres vasos coronarios. Severa calcificación del anillo y plano valvular mitral, leve calcificación aórtica. Corazón aumentado de tamaño. No observo derrame ni engrosamiento pericárdico. Ganglios mediastínicos de tamaño aumentado en ubicación paratraqueal y subcarinal.

Impresión:
Alteración difusa de la vía aérea, de patrón obliterativo, asociado a áreas de atrapamiento aéreo del parénquima, especialmente hacia lóbulos inferiores. Ateromatosis aorto coronaria. Signos de valvulopatía mitral. /addendum 28-Jul-14 Addendum creado por [NOMBRE] Addendum: En antecedentes clinicos debe decir: EPID, tabaquismo negativo.